Tomografía computada de tórax
Hallazgos: Se logra adecuado contraste a nivel de arteria pulmonar y ramas segmentarias. No se observan defectos de llene sugerentes de trombos. Arteria pulmonar a nivel de la bifurcación aumentada de calibre, mide 36 mm. Cámaras cardiacas de tamaño normal, sin desviación de septo y con relación VD/VI menor a 1. Grandes vasos mediastínicos de trayecto y calibre normal. Árbol tráqueo-bronquial principal permeable. Opacidades reticulares intralobulillares periféricas con leve engrosamiento septal asociadas a bronquiolectasias por tracción con una aparente gradiente ápico basal, de predominio posterior, con leve panalización inicial basal posterior bilateral. No se observa derrame pleural. Linfonodos mediastínicos paratraqueales bilaterales aumentados en número, de hasta 10 mm.
Impresión diagnóstica: Examen negativo para tromboembolismo pulmonar. Enfermedad pulmonar difusa con elementos de fibrosis, con patrón de posible UIP. Dilatación del tronco de la arteria pulmonar que puede estar en el contexto de hipertensión pulmonar.